TC de tórax
Hallazgos: Se logra adecuado contraste a nivel de arteria pulmonar y ramas segmentarias. No se observan defectos de llene sugerentes de trombos. Arteria pulmonar a nivel de la bifurcación de calibre normal. Cámaras cardiacas de tamaño aumentado, la aurícula izquierda mide 63 mm. No hay desviación de septo y la relación VD/VI menor a 1. Árbol tráqueo-bronquial principal permeable. Grandes vasos mediastínicos de trayecto y calibre normal. Pulmones bien insuflados, sin imágenes de condensación ni nódulos. Quiste del espacio aéreo de 14 mm en el segmento lateral del LM. Opacidades reticulares basales derechas, posiblemente dadas por hipoventilación. Atelectasia subsegmentaria basal derecha. No se observa derrame pleural. Adenopatías prevasculares y en el ligamento gastrohepático. Hernia hiatal. Esplenomegalia de hasta 16 cm.
Impresión: Examen sin evidencia de tromboembolismo pulmonar. Neumatocele en el LM, inespecífico. Leve cardiomegalia. Adenopatías prevasculares y en el ligamento gastrohepático. Hernia hiatal y esplenomegalia.